Hallazgos:
Árbol traqueo-bronquial principal permeable. No se observa imágenes de condensación ni nódulos. Superficies pleurales y pericardio sin alteraciones. Corazón de tamaño normal. Grandes vasos mediastínicos de trayecto y calibre normales. No se observa linfonodos mediastínicos aumentados de tamaño. Escasa cantidad de tejido tímico en mediastino anterior, posiblemente por hiperplasia. Esqueleto torácico sin lesiones. Lesión focal hepática hipodensa en el domo, de 18 mm.

Impresión:
Estudio sin evidencia de diseminación torácica.